Informe de TC de tórax
Descripción de hallazgos: Examen técnicamente adecuado, con buena opacificación de la arteria pulmonar y sus ramas. Finos defectos de llene lineales centrales en la bifurcación de las ramas para los segmentos anterior y apical del lóbulo superior derecho, subsegmentarias anteriores del lóbulo superior derecho, y en ramas segmentarias y subsegmentarias para los segmentos anterior y lateral del lóbulo inferior derecho. También se observa defectos de llene lineales y centrales y la bifurcación para los segmentos posterior y lateral del lóbulo inferior izquierdo. Tronco de la arteria pulmonar de 30 mm de diámetro. Cámaras cardiacas de tamaño conservado, con relación VD/VI < 1. Aorta elongada con calcificaciones parietales. Ateromatosis coronaria. Resto de los grandes vasos mediastínicos sin alteraciones. No se observan linfonodos mediastínicos aumentados de tamaño. Superficies pleurales y pericardio sin alteraciones. Árbol traqueo-bronquial principal permeable. No se observan imágenes de condensación ni nódulos sospechosos. atelectasia subsegmentaria del segmento posterior del lóbulo inferior izquierdo. Esqueleto torácico sin lesiones. Pequeña hernia hiatal. Hernia de Bochdalek izquierda, con ascenso del ángulo esplénico de colon, polo superior del riñón izquierdo, glándula suprarrenal izquierda y una lesión nodular ovalada paraaórtica de 43 mm visualizada en estudio previo sin cambios significativos. Cambios degenerativos multisegmentarios de la columna cervical baja y dorsal. No se observan lesiones óseas destructivas.
Impresión: Finos defectos de llene en ramas de la arteria pulmonar descritos sugerentes de tromboembolismo pulmonar segmentario bilateral, sin signos de sobrecarga del VD. Leve aumento del diámetro del tronco arteria pulmonar, que puede estar en el contexto de hipertensión pulmonar. Ateromatosis aortocoronaria. Hernia de Bochdalek izquierda, sin signos de complicación. Lesión nodular paraaórtica izquierda, sin cambio respecto estudio previo.